Hallazgos: Árbol traqueo-bronquial principal permeable. Engrosamiento peribronquial difuso. Áreas de vidrio esmerilado, asociado a nódulos centrolobulillares y en árbol en brote, en ambos lóbulos superiores, en el lóbulo inferior izquierdo y en la língula, con foco de condensación y algunas bronquiectasias cilíndricas en este lóbulo. Grandes vasos mediastínicos de calibre normal, permeables. Linfonodos mediastínicos de tamaño normal, algunos con centro con menor realce. Adenopatías hiliares, la de mayor tamaño a izquierda de 10 mm de diámetro menor, con centro hipodenso. Corazón de tamaño normal. Electrodos de marcapaso en aurícula y ventrículo derechos. No se observa derrame pericárdico. No se observa derrame pleural ni neumotórax. Esqueleto torácico sin lesiones. Incidentalmente se observa un mielolipoma suprarrenal izquierdo de 8 mm.
Impresión: Signos de bronquiolitis en ambos lóbulos superiores, lóbulo inferior izquierdo y língula, con foco de condensación y escasas bronquiectasias en este último. Probable origen infeccioso. Por características de las adenopatías hiliares, considerar entre posibles etiologías, germen atípico. Correlacionar con antecedentes. Pequeño mielolipoma suprarrenal izquierdo.